Tomografía computada de tórax

Hallazgos:
Árbol traqueo-bronquial principal permeable. Pulmones sin imágenes de condensación. En el lóbulo superior derecho se identifica al menos tres nódulos subpleurales de bordes mal definidos, de hasta 12 mm (imagen 156). A izquierda se observa nódulos con similares características de hasta 7 mm, en el segmento anterior del LSI (imagen 163) y un engrosamiento nodular intercisural de 13 mm (imagen 141). Moderado a severo derrame pleural bilateral, determina atelectasias segmentarias en ambas bases pulmonares. Corazón de tamaño normal. Pericardio sin alteraciones. Grandes vasos mediastínicos son de trayecto y calibre normales. No se observan linfonodos mediastínicos aumentados de tamaño. Lesiones escleróticas con márgenes permeativos en los cuerpos vertebrales de D6 y D10. Espondilosis multisegmentaria. Catéter subclavio izquierdo con extremo distal en vena cava superior. Lesiones focales hipodensas en el parenquima hepatico.

Impresión:
Nódulos pulmonares bilaterales y lesiones óseas de aspecto agresivo, compatibles con implantes secundarios de primario conocido. Moderado a severo derrame pleural bilateral. Lesiones focales hepaticas que deben ser estudiadas en forma dirigida.